TC de tórax
Descripción de hallazgos: Examen con aceptable opacificación de la arteria pulmonar y sus ramas segmentarias, con artefactos de movimiento que limitan la exploración en las bases pulmonares. En estas condiciones: No se observan defectos de llene en el árbol arterial pulmonar principal ni segmentario compatibles con trombos. Tronco de la arteria pulmonar de 26 mm de diámetro. Cámaras cardiacas de tamaño conservado, con relación VD/VI < 1. Grandes vasos mediastínicos de calibre conservado. No se observan linfonodos mediastínicos aumentados de tamaño. Derrame pleural bilateral de leve cuantía. Árbol traqueo-bronquial principal permeable. Pulmones hipoinsuflados, con atelectasias en segmentos basales de ambos lóbulos inferiores. Retículo intralobulillar y escaso vidrio esmerilado en el aspecto declive de ambos lóbulos superiores. Puede corresponder a fenómenos de hipoinsuflación. No se observan nódulos parenquimatosos sospechosos. No se identifica lóbulo tiroídeo derecho. Nódulo de 8 mm en el aspecto inferior del lóbulo tiroídeo izquierdo que se proyecta al mediastino superior. Esqueleto torácico sin lesiones traumáticas ni infiltrativas evidentes.
Impresión: Examen sin evidencias de tromboembolismo pulmonar actual en los segmentos evaluables. Derrame pleural bilateral de leve cuantía. Atelectasias bibasales. Nódulo tiroídeo izquierdo. No se observa lóbulo tiroídeo derecho. Correlacionar con antecedentes quirúrgicos y evaluar con ecografía.